Informe de TC de tórax
Hallazgos: No se observa defectos de llene en el árbol arterial pulmonar compatibles con trombos. Tronco de la arteria pulmonar de 27 mm de diámetro. Cámaras cardiacas de tamaño conservado, con relación VD/VI < 1. Grandes vasos mediastínicos de calibre normal. No se observan linfonodos mediastínicos aumentados de tamaño. Superficies pleurales y pericardio sin alteraciones. Tráquea y bronquios principales permeables. Opacidades centrolobulillares en el lóbulo medio y el segmento posterior del lóbulo superior derecho Atelectasia del lóbulo inferior derecho y subsegmentaria basal izquierda. Alambres de esternotomía continuos en línea media.
Impresión: Examen sin evidencias de tromboembolismo pulmonar. Opacidades centrolobulillares en lóbulo medio y segmento posterior del lóbulo superior derecho de aspecto inflamatorio-infeccioso. Atelectasia del lóbulo inferior derecho y subsegmentaria basal izquierda.